Hallazgos: Vía aérea principal permeable. No se observa imágenes de condensación. Algunos micronódulos focales en el segmento apicoposterior del lóbulo superior izquierdo y apical del lóbulo superior derecho de similar cuantía y distribución que en examen previo de 2010. Fenómenos de impactación mucosa aislada en el lóbulo inferior izquierdo. No se observa derrame pleural ni neumotórax. Grandes vasos mediastínicos de trayecto y calibre normales. Corazón de tamaño normal. Leve engrosamiento pericárdico difuso sin cambios significativos. Linfonodos mediastínicos de tamaño normal y de similar distribución que en examen previo.
Impresión: Control de sarcoidosis con escaso compromiso micronodular pulmonar de lóbulos superiores sin variaciones significativas. Leve engrosamiento pericárdico.